TC DE TÓRAX

DESCRIPCIÓN DE HALLAZGOS:
Árbol tráqueo-bronquial principal permeable. Pulmones bien insuflados, sin imágenes de condensación ni nódulos sospechosos. Leve derrame pleural bilateral, simétrico, sin signos de loculación. Engrosamiento pleural focal anterior bilateral y zonas de aumento de atenuación de partes blandas mal delimitado en el tejido adiposo extrapleural y que se extiende a la pared en el lado derecho, sin evidencias de captación significativa del medio de contraste. Aumento de densidad difuso del mediastino en todos los compartimentos, más evidente en el anterior de aspecto edematoso, con algunos linfonodos levemente aumentados de tamaño y una imagen nodular mal definida adyacente a la vena cava superior de 29 mm. Algunos linfonodos mediastínicos aumentados de tamaño. Grandes vasos mediastínicos de trayecto y calibre normal. Dudosos defectos de llene en el territorio vascular pulmonar en los lóbulos inferiores. Corazón de tamaño normal. Leve engrosamiento del pericardio. Edema de las partes blandas de la pared torácica. No se observan lesiones óseas destructivas. Pequeña hernia de Bochdalek.

IMPRESIÓN:
Edema difuso del mediastino. Leve derrame pleural bilateral. Edema de la pared torácica. Dudosos defectos de llene en la circulación pulmonar que pueden corresponder a trombos.